Informe de TC de tórax
Antecedentes clínicos: Metástasis óseas de origen desconocido. Enfermedad renal crónica.
Hallazgos: Vía aérea permeable y de calibre conservado. Nódulos pulmonares bilaterales de distintos tamaños, de hasta 10 mm en el pulmón derecho (imagen 93 y 161). No se observan focos de condensación. Atelectasias basales bilaterales. Derrame pleural marginal derecho. Aorta de trayecto y calibre conservado. Placas de ateroma en la pared aórtica. Arteria pulmonar de calibre normal. Corazón aumentado de tamaño a expensas de las aurículas. Líquido pericárdico en la región inferior y anterior linfonodos hiliares y mediastínicos de tamaño normal. Nódulo tiroideo en el istmo de 17 mm. Hernia hiatal con contenido adiposo. Lesión lipomatosa sub escapular izquierda de 28 mm en el eje axial. Esclerosis de cuerpos vertebrales dorsales compatible con filtración neoplásica. Aumento de grosor de las partes blandas perivertebral en relación la T5 y T6. Compromiso infiltrativo de la cuarta costilla izquierda, asociado aumento de partes blandas adyacentes.
Impresión diagnóstica: Nódulos pulmonares bilaterales compatibles con metástasis. Esclerosis ósea, mayor en columna dorsal, de aspecto infiltrativo neoplásico.